TC de tórax
Hallazgos: No se observan defectos de llene en el árbol arterial pulmonar y ramas principales, compatibles con trombos. Persiste trombosis subtotal de la vena cava superior, insinuándose en la aurícula derecha. No se observan otros trombos intracardiacos. El control actual se objetiva trombosis total de la vena innominada y de la vena subclavia izquierda proximal, con extensión del trombo al origen de la vena yugular izquierda. Vena yugular derecha dilatada, con trombosis subtotal. Trombosis parcial de la vena yugular externa derecha, con trombo insinuándose en su confluencia con la vena subclavia derecha. Circulación colateral en región axilar y de la pared torácica posterior derecha. El resto de los grandes vasos del mediastino son permeables, de calibre normal. Cámaras cardíacas de tamaño conservado, con relación del VD/ VI menor de 1. Tráquea y bronquios principales permeables. No se observa focos de condensación. Leve aumento de las bandas atelectásicas bibasales. No han aparecido nuevos nódulos pulmonares mayores de 5 mm. Persiste la masa sólida mediastínica anterior, sin cambios significativos. Resto del examen sin cambios.
Impresión: Masa sólida del mediastino anterior aspecto neoplásico, sin cambios significativos. Trombosis subtotal de la vena cava superior insinuándose en aurícula derecha, y de la vena subclavia izquierda proximal insinuándose en confluencia de la vena yugular izquierda. Trombosis subtotal de la vena yugular derecha, de aspecto agudo. Trombosis parcial de la vena yugular externa derecha, insinuándose el origen de la vena subclavia ipsi lateral. Trombosis completa de la vena innominada.